Hallazgos:
Examen técnicamente adecuado, con buena opacificación de la arteria pulmonar y sus ramas. No se observan defectos de llene en el árbol arterial pulmonar compatibles con trombos. Tronco de la arteria pulmonar de 25 mm de diámetro. Cámaras cardiacas de tamaño conservado, con relación VD/VI < 1. Calcificaciones coronarias y en el plano valvular aórtico. No se observa derrame pericárdico. Grandes vasos mediastínicos de trayecto y calibre habitual. Ateromatosis parcialmente calcificada de vasos supraaórticos y aorta, con algunas placas irregulares en el arco y aorta descendente. Catéter venoso yugular derecho con extremo distal en vena cava superior. No se observan linfonodos mediastínicos aumentados de tamaño. Moderado neumomediastino en todos sus compartimentos, asociado a extenso enfisema de las partes blandas de la región cervical y de la pared torácica. Mínimo neumotórax apical derecho, con tubo pleural en el aspecto posterior de la superficie pleural en LSD. No se observa derrame pleural. Árbol traqueo-bronquial principal permeable. Tubo traqueal con extremo distal a 36 mm de la carina. Abundante contenido endoluminal mucoso en el bronquio para el lóbulo inferior izquierdo, con obstrucción completa de todos sus bronquios segmentarios. Enfisema pulmonar centroacinar confluente bilateral. Foco de condensación - atelectasia en el segmento superior y basal posterior del LII. Opacidades en vidrio esmerilado en la língula y en ambos lóbulos inferiores, con mayor compromiso de la periferia. Estas opacidades se asocian a pequeñas imágenes quísticas. Nódulo sólido de morfología lobulada en el segmento apicoposterior del LSI de 17 mm, con retracción de la pleura. Nódulo calcificado paracisural derecho de 7 mm, de aspecto no sospechoso. Esqueleto torácico sin lesiones de aspecto agresivo.

Impresión:
Examen sin evidencias de tromboembolismo pulmonar. Mínimo neumotórax apical derecho, moderado neumomediastino y extenso enfisema de las partes blandas cervicotorácicas. Condensación - atelectasia parcial del LII, con extenso tapón mucoso bronquial. Vidrio esmerilado bibasal periférico, hallazgo indeterminado para neumonía por COVID 19. Nódulo del lóbulo superior izquierdo, de naturaleza indeterminada. Ateromatosis aortocoronaria y de vasos supraaórticos, con placas irregulares en la aorta descendente.